HALLAZGOS:
Examen técnicamente adecuado, con buena opacificación de la arteria pulmonar y sus ramas. No se observan defectos de llene en el árbol arterial pulmonar compatibles con trombos. Tronco de la arteria pulmonar de 29 mm de diámetro. Cámaras cardiacas de tamaño conservado, con relación VD/VI < 1. Grandes vasos mediastínicos de calibre conservado. Defecto de llene en trayecto de la vena innominada. Superficies pleurales y pericardio sin alteraciones. Vía aérea central permeable. Engrosamiento bronquial difuso de aspecto inflamatorio y secreciones traqueobronquiales. Pulmones sin imágenes de condensación. Persisten sin cambios significativos de tamaño los nódulos pulmonares descritos en estudio previo. A modo de ejemplo: Nódulo de 5 mm de lóbulo superior derecho (imagen 109). Nódulos de 4 y 5 mm del lóbulo medio (imagen 177 y 174). Nódulo de 5 mm con calcificación puntiforme en lóbulo inferior derecho (imagen 185). Nódulo de 5 mm del lóbulo inferior izquierdo (imagen 183). No han aparecido nuevos nódulos mayores de 4 mm Numerosos linfonodos mediastínicos parcialmente calcificados, sin variación. Esqueleto torácico sin lesiones de aspecto destructivo ni infiltrativo evidentes. Catéter venoso izquierdo, con extremo distal en vena cava superior. En segmentos visibles del abdomen se identifica la lesión del fondo gástrico ya conocida con infiltración esplénica y un nódulo suprarrenal izquierdo sin variación significativa. Divertículos de colon.

IMPRESIÓN DIAGNÓSTICA:
Examen sin evidencia de tromboembolismo pulmonar. Defecto de llene en vena innominada, que puede corresponder a un trombo dado antecedentes, menos posiblemente por artefacto de flujo. Nódulos pulmonares estables. Lesión del fondo gástrico con infiltración esplénica, sin cambios significativos. Diverticulosis colónica.